HALLAZGOS:
Contraste adecuado de la arteria pulmonar y sus ramas, no se observaron trombos. Tronco de la arteria pulmonar de calibre normal, mide 28 mm. Corazón de tamaño normal, no se observa derrame pericárdico. Calcificaciones en arterias coronarias y en los velos de la válvula aórtica. Aorta de calibre normal, permeable, con calcificaciones parietales, así como en los troncos supraaórticos. No se observa derrame pleural. Cisura accesoria en el lóbulo superior derecho. Atelectasia del lóbulo inferior izquierdo y de los segmentos basales posterior y lateral del lóbulo inferior derecho. El bronquio lobar inferior izquierdo se encuentra ocupado por contenido hipodenso, así como bronquios segmentarios. No se identificaron adenopatías. Tubo traqueal con extremo distal a 52 mm de la carina. Múltiples nódulos pulmonares sólidos de distintos tamaños, de distribución aleatoria, mayores en las bases, alcanzan hasta 19 mm. Pequeños focos de condensación peribroncovasculares bilaterales en todos los lóbulos. Leve enfisema pulmonar paraseptal y centrolobulillar. Catéteres yugulares bilaterales con extremos en vena cava superior. Sonda enteral avanzada a estómago. Lesiones osteolíticas en el cuerpo del esternón, con compromiso de la cortical interna.

IMPRESIÓN DIAGNÓSTICA:
Sin evidencias de tromboembolismo pulmonar. Múltiples pequeños focos de condensación bilaterales. Nódulos pulmonares bilaterales compatibles con diseminación hematógena, posiblemente correspondan a implantes secundarios. Atelectasia del lóbulo inferior izquierdo, con signos de obstrucción bronquial. Mínimo enfisema pulmonar. Ateromatosis aortocoronaria y de troncos supraaórticos. Lesiones osteolíticas esternales.